Hallazgos:
Árbol traqueo bronquial principal de calibre conservado y permeable. Los nódulos descritos en estudio previo se encuentran de similares características, en particular el mayor ubicado en el segmento basal anterior del lóbulo inferior derecho, sigue midiendo 7 mm de diámetro mayor. No se identifican nuevos nódulos. No se observan signos de derrame pleural ni neumotórax. Persiste la leve dilatación de la aorta torácica, sin cambios respecto a estudio previo. Placas de ateromatosis cálcica a nivel de arco aórtico y arterias coronarias. Corazón de tamaño normal, sin derrame pericárdico. No se identifican linfonodos mediastínicos aumentados de tamaño.

Impresión:
Nódulos pulmonares bilaterales, de naturaleza indeterminada, sin cambios. Ateromaosis cálcica aórtica y coronaria.